TC DE TÓRAX

DESCRIPCIÓN DE HALLAZGOS:
Traquea y bronquios principales permeables, de calibre conservado. Pulmones adecuadamente insuflados, sin imágenes de condensación ni nódulos. Se mantienen sin variación significativa las tenues imágenes reticulares intralobulillares subpleurales de predominio bibasal, asociada a algunas áreas de bronquioelectasias por tracción. No se observa panalización. No se observa derrame pleural. Corazón sin cambios. Leve engrosamiento pericárdico. Grandes vasos mediastínicos de trayecto y calibre conservado. El tronco de la arteria pulmonar mide 29 mm, la aorta ascendenten30 mm y la aorta descendente 24 mm, de diámetro mayor respectivamente. Las adenopatías subcarinales aumentadas de tamaño previamente descritas, no presentan variaciones significativas, así como también las imágenes ovaladas con calcificaciones en relación a la pared anterior del esófago. Se mantiene dudosa imagen de engrosamiento parietal en esófago distal, sin variaciones. Linfonodos axilares bilaterales, de hasta 10 mm de diámetro menor, sin cambios. Esqueleto óseo torácico sin lesiones destructivas.

IMPRESIÓN DIAGNÓSTICA:
Estabilidad del compromiso parenquimatoso con elementos de fibrosis y pericárdico, en contexto de enfermedad de tejido conectivo. Adenopatías subcarinales sin variación significativa.